Informe de TC de tórax
Antecedentes: Osteosarcoma etapa IV. Se compara con tomografías previas, última de agosto de 2018.
Hallazgos: Vía aérea principal permeable. El nódulo parcialmente calcificado en relación al plano de sutura apical izquierdo permanece estable, mide 14 mm. Los restantes nódulos pulmonares que se controlan han aumentado de tamaño, p.ej. una lesión lobulada parcialmente calcificada del segmento apical del lóbulo superior derecho mide 20 mm y medía 17 mm, otra lingular aumentó de 9 de 16 mm y un nódulo basal izquierdo parcialmente calcificado aumentó de 8 a 9 mm, otro del segmento superior del lóbulo inferior derecho mide 14 mm y media 8 mm. No han aparecido otros nódulos. No se observa derrame pleural. Grandes vasos mediastínicos permeables. Corazón de tamaño normal. No se observa derrame pericárdico. Adenopatía subaórtica parcialmente calcificada de 35 mm en su eje mayor que previamente medía 20 mm. Gran hernia diafragmática, conocida. Catéter reservorio con extremo distal en vena cava superior. Secuelas de fracturas costales izquierdas.
Impresión diagnóstica: Aumento de tamaño significativo de los nódulos pulmonares bilaterales y de la adenopatía subaórtica.